INFORME DE TC DE TÓRAX

HALLAZGOS:
Gran masa mediastínica heterogénea e infiltrativa que ocupa todo los espacios prevascular, paratraqueal, subcarinal e hilios pulmonares, determina estenosis de la traquea en todo su trayecto, especialmente a nivel de la carina donde tiene un lumen de 2 x 4 mm, bronquio fuente derecho colapsado y bronquio fuente izquierdo permeable pero estenótico. Compresión de la vena cava superior, oclusión de vena braquiocefalica izquierda. Arteria pulmonar y aorta permeables, de calibre normal. Troncos arteriales rodeados por la masa sin oclusión. No se reconoce al timo ni la tiroides. Pulmones hipoinsuflados, sin imágenes de condensación ni nódulos. Derrame pleural bilateral leve. Corazón de tamaño normal. Moderado derrame pericárdico. Esqueleto sin lesiones visibles.

IMPRESIÓN DIAGNÓSTICA:
Gran masa infiltrativa del mediastino, en su diagnostico diferencial considerar neoplasia de células germinales, tímica, y linfoma. Estenosis critica de la traquea.